TC de tórax

Hallazgos:
Tráquea y bronquios permeables y de calibre normal. No se observan nódulos pulmonares. Bandas atelectásicas basales bilaterales. Superficies pleurales normales. Grandes vasos de configuración y calibre conservado. Corazón de tamaño normal. Linfonodos hiliares y mediastínicos sin alteraciones.

Impresión:
Examen sin hallazgos sugerentes de diseminación secundaria intratorácica. Bandas atelectásicas bilaterales.